Tomografía computada de tórax
Descripción de hallazgos: Aorta torácica de calibre y trayecto conservados en todos sus segmentos. La porción sinusal mide 47 mm, el segmento sinotubular mide 36 mm y la aorta ascendente mide 35 mm. No se observan hematomas intramurales, flaps de disección ni úlceras penetrantes. Tronco de la arteria pulmonar de 24 mm de diámetro. Corazón de tamaño normal. Linfonodos mediastínicos de tamaño normal. Superficies pleurales y pericardio sin alteraciones. Árbol traqueo-bronquial principal permeable. Pulmones adecuadamente insuflados, sin imágenes de condensación ni nódulos sospechosos. Pequeño nódulo calcificado de 3 mm del lóbulo superior derecho, benigno. Esqueleto torácico sin lesiones. Foco de enostosis de 8 mm en la cabeza humeral izquierda. Nódulo suprarrenal derecho de 10 mm y 26 UH de atenuación en la fase no contrastada .
Impresión: Examen sin evidencia de patología aórtica aguda. Nódulo suprarrenal derecho, de naturaleza indeterminada.